Informe de TC de tórax
Hallazgos: Árbol tráqueo-bronquial principal permeable. Pulmones adecuadamente insuflados, sin imágenes de condensación ni nódulos. Superficies pleurales y pericardio sin alteraciones. Corazón de tamaño normal. Leve cantidad líquido pericárdico. Grandes vasos mediastínicos de trayecto y calibre normales. Tronco de la arteria pulmonar de 27 mm de diámetro. No se observa linfonodos aumentados de tamaño. En la mama izquierda se identifica un nódulo de 25 mm de diámetro, de bordes irregulares, con realce heterogéneo, compatible con diagnóstico de referencia. Esqueleto torácico sin lesiones traumáticas ni infiltrativas evidentes. Cambios degenerativos en columna dorsal media e inferior. Reservorio de quimioterapia en la región pectoral derecha, con extremo distal en aurícula derecha. Muy pequeños nódulos hipodensos tiroideos. Pequeña hernia hiatal por deslizamiento.
Impresión diagnóstica: Nódulo mamario izquierdo de aspecto neoplásico, sin evidencia de compromiso secundario en el tórax. Pequeña hernia hiatal.